Tomografía computada de tórax

Descripción de hallazgos:
Árbol traqueo-bronquial principal permeable. Reticulaciones subpleurales posteriores en ambos lóbulos inferiores, de distribución homogénea, con dilatación bronquial periférica aislada en el segmento basal anteromedial. No se observa panal. No se observa imágenes de condensación ni nódulos sospechosos. Opacidades focales en vidrio esmerilado en el lóbulo inferior izquierdo (imagen 147 y 162). Pequeños nódulos calcificados, el mayor de 4mm en segmento anterior del LSD, benignos. Superficies pleurales sin alteraciones. Derrame pericárdico leve. Corazón de tamaño normal. Calcificaciones de la válvula aórtica. Aorta torácica trayecto y calibre conservado. Aumento calibre del tronco de la arteria pulmonar, mide 32 mm.. Placas de ateroma calcificada de la aorta, las ramas supraaórticas y de las arterias coronarias. No se observan linfonodos mediastínicos aumentados de tamaño. Marcados cambios degenerativos de la columna dorsal, con disminución de altura de los cuerpos dorsales medios. No se observan lesiones óseas destructivas.

Impresión:
Reticulado subpleural de predominio basal que puede ser propio de la edad o estar en contexto de una enfermedad intersticial inicial. Opacidades focales en vidrio esmerilado, inespecíficas. Se sugiere control. Derrame pericárdico leve. Ateromatosis aortocoronaria y de los vasos supraaórticos.